HALLAZGOS:
Examen limitado por artefacto de movimiento respiratorio. Tráquea y bronquios principales de calibre normal, permeables. Nódulo de 5 mm de ubicación subpleural en segmento superior del lóbulo inferior derecho (imagen 132). No se observan otros nódulos mayores de 5 mm. Grandes vasos mediastínicos de calibre conservado. Placas ateromatosas calcificadas en aorta. Troncos supraaórticos elongados. Como variante anatómica la AC común izquierda nace del tronco braquiocefálico derecho. Corazón de tamaño normal. Leve cantidad de líquido pericárdico. Derrame pleural bilateral de leve cuantía, con espesores de hasta 18 mm. No se identifican adenopatías mediastínicas ni axilares. Cambios degenerativos de la columna dorsal. No se identifican lesiones óseas destructivas evidentes.

IMPRESIÓN:
pequeño nódulo pulmonar derecho de naturaleza indeterminada. Leve derrame pericárdico y pleural bilateral. Ateromatosis aortocoronaria.